TC de tórax
Hallazgos: Árbol tráqueo-bronquial principal permeable. No se observa imágenes de condensación. Nódulo en vidrio esmerilado de 5 mm en el segmento posterior del lóbulo superior derecho (imagen 61), se observan otros nódulos menores de 4 mm. Enfisema centro-lobulillar moderado. Superficies pleurales y pericardio sin alteraciones. Corazón de tamaño normal. Aorta y arteria pulmonar de calibre y trayecto conservado. Placas ateromatosas calcificadas aórticas. Calcificaciones coronarias Catéter venoso yugular derecho con su extremo en la aurícula derecha. Llama la atención la disminución de calibre del tronco braquiocefálico derecho, que sugiere secuela de trombosis crónica. Vena yugular izquierda permeable, filiforme. Circulación colateral por el mediastino de la pared torácica. Venas subclavias y tronco braquiocefálico izquierdo permeables y de calibre normal. No se observa linfonodos mediastínicos aumentados de tamaño. Pequeño nódulo tiroideo izquierdo hipodenso, de 54 mm. Foco de enostosis de 8 mm en la clavícula izquierda. Riñones disminuidos de tamaño, el izquierdo con imágenes quísticas, uno de ellos de contenido denso de 47 mm de diámetro. Como variante anatómica la arteria hepática derecha se origina en la arteria mesentérica superior.
Impresión diagnóstica: Vena yugular izquierda disminuida de calibre, como secuelas de una trombosis antigua. Disminución de calibre del tronco braquiocefálico derecho que sugieran una trombosis crónica también a este nivel. Nódulo pulmonar derecho en vidrio esmerilado, se sugiere controlar. Moderado enfisema pulmonar.